TC DE TÓRAX
HALLAZGOS: Tráquea y bronquios permeables, de calibre normal. Parénquima pulmonar sin focos de condensación ni nódulos sospechosos. Superficies pleurales normales, sin derrame. Grandes vasos del mediastino de trayecto y calibre normal. Vía venosa en vena cava superior. Corazón de tamaño normal. No se observan linfonodos mediastínicos o hiliares aumentados de tamaño. No se observan lesiones óseas sospechosas.
IMPRESIÓN: Examen sin hallazgos sugerentes de compromiso secundario del tórax.